INFORME DE TC DE TÓRAX
DESCRIPCIÓN DE HALLAZGOS: Vía aérea principal permeable. Engrosamiento bilateral de las paredes bronquiales. No se observan focos de condensación. Dos nódulos pulmonares sólidos de 3 y 6 mm en el segmentos apical y otro nódulo de 6 mm en el segmento posterior del lóbulo superior derecho. Enfisema pulmonar centrolobulillar bilateral. No se observa derrame pleural. Grandes vasos mediastínicos de calibre conservado, con extensas placas de ateroma calcificadas parietales aórticas y en troncos supraaórticos. Corazón de tamaño normal. Calcificaciones en arterias coronarias. Linfonodos mediastínicos de tamaño normal. Dilatación de la vía biliar intra y extrahepática, mide 12 mm a nivel del colédoco. Imágenes hipodensas renales bilaterales, la mayor de 30 mm a izquierda, posiblemente quistes. Marcados cambios degenerativos en columna dorsal y disminución de altura de algunos cuerpos vertebrales medios e inferiores.
IMPRESIÓN: Nódulos pulmonares derechos de naturaleza indeterminada. Enfisema pulmonar. Ateromatosis cálcica aórtica y de arterias coronarias. Dilatación de la vía biliar intra y extrahepática.